TC DE TÓRAX
HALLAZGOS: Árbol tráqueo-bronquial principal permeable. Grandes vasos mediastínicos de trayecto y calibre normal. No se observa linfonodos mediastínicos aumentados de tamaño. Pulmones sin imágenes de condensación ni nódulos mayores de 3 mm. Banda atelectásica basal izquierda. No se observa derrame pleural. Corazón de tamaño normal.
IMPRESIÓN DIAGNÓSTICA: Examen sin hallazgos de significado patológico.